Hallazgos:
Examen técnicamente adecuado, con buena opacificación de la arteria pulmonar y sus ramas. No se observan defectos de llene en el árbol arterial pulmonar compatibles con trombos. Tronco de la arteria pulmonar de 21 mm de diámetro. Cámaras cardiacas de tamaño conservado, con relación VD/VI menor a 1. Superficie pericárdica sin alteraciones. Grandes vasos mediastínicos de tamaño conservados No se observa derrame pleural. No se observan linfonodos mediastínicos ni axilares aumentados de tamaño. Árbol traqueo-bronquial principal permeable. Múltiples opacidades parenquimatosas en vidrio esmerilado principalmente periféricas, algunas nodulares, que compromete todos los lóbulos pulmonares. En el esqueleto torácico no se observan lesiones óseas destructivas. Cambios degenerativos dorsales. Densidad hepática disminuida en forma difusa.

Impresión diagnóstica:
Examen sin evidencias de tromboembolismo pulmonar. Neumopatía multifocal, con hallazgos altamente sospechosos de neumonia por COVID 19. Esteatosis hepática.